TOMOGRAFÍA COMPUTADA DE TÓRAX
Antecedentes Traqueostomizado. Aumento de las secreciones en vía aérea. Obs neumonía. Hallazgos. Cánula de traqueostomía bien posicionada. Engrosamiento difuso de paredes bronquiales bilaterales, homogéneas y de contorno bien delimitado. No se observa ocupación bronquial. Área de aumento atenuación en vidrio esmerilado parcheado en el lóbulo superior izquierdo. Algunas opacidades focales peribronquiales y periféricas basales bilaterales. Banda atelectásica en el lóbulo medio. No se identifican focos de condensación ni nódulos mayores de 4 mm. Superficies pleurales normales. Aorta torácica y arteria pulmonar de calibre conservado. Corazón con prominencia del VI. Leve derrame pericárdico. Disminución de la densidad sanguínea que sugiere algún grado de anemia. Sonda enteral avanzada al abdomen. Linfonodos mediastínicos e hiliares de tamaño normal. Estructura ósea sin lesiones destructivas o infiltrativas. Nódulo tiroideo. Hepatoesplenomegalia. Líquido libre intraabdominal.
IMPRESIÓN DIAGNÓSTICA: Signos inflamatorios bronquiales. Opacidades focales con atenuación en vidrio esmerilado parcheadas inespecíficas que impresionan en contexto inflamatorio. Leve derrame pericárdico.